Tomografía computada de tórax
Hallazgos: Tráquea y bronquios principales permeables. Pulmones sin imágenes de condensación. No se observan nódulos pulmonares de aspecto sospechoso mayores de 3 mm. Pequeños nódulos calcificados menores a 2 mm en el lóbulo inferior derecho y en el lóbulo superior izquierdo, y un nódulo de 5 mm subpleural en el aspecto posterior del lóbulo inferior que no ha variado respecto a examen del 2014, benignos. Grandes vasos mediastínicos de calibre y trayecto conservado. No se observan linfonodos mediastínicos ni hiliares aumentados de tamaño. Pericardio y superficies pleurales sin alteraciones. Esqueleto óseo torácico sin lesiones infiltrativas evidentes. Lesión nodular mamaria derecha lobulada de 14 mm de diámetro mayor y con densidad de partes blandas, que no ha variado significativamente de tamaño.
Impresión: Examen sin evidencia de diseminación torácica de primario conocido. Nódulo mamario derecho, sin cambios.